Hallazgos: Árbol traqueo-bronquial principal permeable, con leve engrosamiento bronquial bilateral. Algunas bronquiectasias y bronquiolectasias bilaterales, principalmente en lóbulos superiores. Opacidades reticulares subpleurales bilaterales asociadas a bronquiolectasias por tracción y algunos focos de panalización, de predominio en lóbulos superiores y a derecha, que se acompaña de vidrio esmerilado peribroncovasculares en lóbulos inferiores. Todos estos hallazgos ha permanecido estables respecto a examen previo. Pequeño granuloma calcificado de 4 mm ubicado en segmento apical del lóbulo superior derecho. No se observa nódulos de carácter sospechoso Superficies pleurales y pericardio sin alteraciones. Corazón de tamaño normal. Grandes vasos mediastínicos de trayecto y calibre normales. No se observa linfonodos mediastínicos aumentados de tamaño. Fracturas parcialmente consolidadas del cuarto a décimo arco costal derecho, algunas desplazadas. Pequeña hernia hiatal por deslizamiento. Glándula tiroides aumentada de tamaño y de parénquima heterogéneo.
Impresión: Enfermedad pulmonar intersticial fibrosa con patrón de UIP, posiblemente en contexto de enfermedad de base, estable. Algunas bronquiectasias bilaterales. Bocio difuso. Pequeña hernia hiatal.